Hallazgos: Árbol traqueo-bronquial principal permeable. Pequeña imagen nodular dependiente de la pared en el tercio medio de la tráquea que mide 4 mm, que persiste tras la tos. Atelectasias subsegmentarias del lóbulo inferior derecho. No se observa imágenes de condensación ni nódulos sospechosos. Opacidades lineales y en vidrio esmerilado de distribución parcheada peribroncovasculares y periféricas en el lóbulo superior izquierdo, lóbulo inferior izquierdo y lóbulo medio. Derrame pleural laminar derecho. No se observa derrame pericárdico. Corazón de tamaño normal. Grandes vasos mediastínicos de trayecto y calibre normales. No se observa linfonodos mediastínicos aumentados de tamaño. Fracturas antiguas de arcos costales posteriores de la 4°,5° y 6° y lateral de la 3° costilla a derecha. Tiroides aumentada de tamaño, heterogénea, con nódulo parcialmente calcificado de 18 mm, otro en LTD de 9 mm. Pequeña imagen nodular suprarrenal derecha de 9 mm.
Impresión: Focos de vidrio esmerilado bilaterales de aspecto inflamatorio. Atelectasias en lóbulo inferior derecho. Derrame pleural laminar derecho. Pequeño nódulo parietal traqueal, inespecífico. Bocio y nódulos tiroideos.